Informe de TC de tórax
Hallazgos: Árbol traqueobronquial principal permeable. No se observan focos de condensación. Extenso enfisema pulmonar centrolobulillar y paraseptal bilateral. Algunos nódulos pulmonares bilaterales de hasta 4 mm. No se observa derrame pleural ni neumotórax. Focos de engrosamiento pleural apical bilaterales. Grandes vasos mediastínicos de calibre normal. Cámaras cardíacas de tamaño conservado. No se observa derrame pericárdico. Calcificaciones parietales de la aorta y arterias coronarias. Linfonodos mediastínicos de tamaño normal. Nódulos tiroideos hipodensos, el mayor de 4 mm. Pequeñas imágenes focales hipodensas hepáticas y esplénicas, estas últimas de hasta 11 mm.
Impresión: Extenso enfisema pulmonar. Nódulos pulmonares bilaterales de naturaleza indeterminada. Ateromatosis cálcica aórtica y coronaria.